INFORME DE TC DE TÓRAX
DESCRIPCIÓN DE HALLAZGOS: Examen limitado por artefacto de movimiento. Adecuado contraste de la arteria pulmonar y sus ramas principales. No se observa defectos de llene sugerentes de trombos. La arteria pulmonar es de calibre normal, mide 20 mm a nivel del tronco. Corazón aumentado de tamaño. La relación VD/VI es menor a 1. Grandes vasos mediastínicos de calibre y trayecto normales. Tráquea y bronquios principales permeables. Opacidad parenquimatosa en vidrio esmerilado difusa bilateral de predominio en las bases asociada a engrosamiento septal y del intersticio axial. No se observa derrame pleural ni neumotórax. No se identifica linfonodos mediastínicos aumentados de tamaño. Nódulo hipodensos de hasta 5 mm en el lóbulo tiroideo derecho.
IMPRESIÓN: Examen negativo para tromboembolismo pulmonar. Signos de congestión pulmonar de origen cardiogénico. Considerar entre los diagnósticos diferenciales embolía de líquido amniótico. Cardiomegalia. Bocio multinodular.